Hallazgos:
Árbol traqueo-bronquial principal permeable. Atelectasia subsegmentaria del segmento medial del lóbulo medio y lingula. Múltiples imágenes nodulares confluentes y algunas de aspecto cordonal, en segmento posterior del lóbulo inferior izquierdo, algunas parcialmente calcificadas , asociadas a fenómenos atelectásicos subsegmentarios y bronquioloectasias. Adyacente a la pleura de este mismo segmento, se observa otra imagen nodular de 8 mm, que puede corresponder a un linfonodo subpleural. . Superficies pleurales y pericardio sin alteraciones. Corazón de tamaño normal. Grandes vasos mediastínicos de trayecto y calibre normales. No se observan linfonodos mediastínicos aumentados de tamaño. Esqueleto torácico sin lesiones. Las imágenes del abdomen superior muestran pequeñas calcificaciones esplénicas.

Impresión:
Múltiples lesiones nodulares confluentes en segmento posterior del lóbulo inferior izquierdo, parcialmente calcificadas, sugerentes de broncoceles. Atelectasia retractil parcial del LM y lingula. Pequeños granulomas esplénicos.